INFORME DE TC DE TÓRAX
DESCRIPCIÓN DE HALLAZGOS: Neumotórax laminar a izquierda. Drenaje pleural izquierdo ingresando en el cuarto espacio intercostal izquierdo. Se sitúa en una cisura pleural accesoria con su extremo distal en situación paramediastínica a la altura del tronco de la arteria pulmonar. Focos de condensación periféricos en segmentos basales de ambos lóbulos inferiores, se asocian a pequeños derrames pleurales basales. Arbol traqueobronquial principal permeable. Línea venosa en vena cava superior. Cámaras cardiacas de tamaño normal. No se observa derrame pericárdico.
IMPRESIÓN: Pequeño neumotórax laminar. Drenaje pleural izquierdo en el plano de la cisura pleural accesoria. Derrame pleural bilateral de escasa cuantía asociado a foco de condensación de los lóbulos inferiores posiblemente por fenómenos atelectásicos. Fracturas costales a izquierda.